Hallazgos:
Vía aérea principal permeable. Bandas parenquimatosas densas en lóbulo medio asociadas a fenómenos de retracción y pequeño foco de condensación periférico en el segmento basal anterior del lóbulo inferior derecho de aspecto cicatricial, sin cambios. Nódulo pulmonar en vidrio esmerilado con broncograma aéreo de 7 mm en el segmento basal posterior del lóbulo inferior derecho y nódulo en vidrio esmerilado de 5 mm en el segmento basal posterior del lóbulo inferior izquierdo, sin cambios. No se observa derrame pleural ni neumotórax. Grandes vasos mediastínicos de trayecto y calibre normales. Corazón de tamaño normal. Calcificaciones en arterias coronarias. Pequeñas imágenes nodulares en el mediastino anterior izquierdo, con un nódulo sólido dominante de 8 x 10 mm, estable en tamaño. Linfonodos mediastínicos de tamaño y morfología normales. Foco esclerótico en el manubrio esternal a derecha de 10 mm, sin cambios. Lesión focal hepática hipodensa de 20 mm de aspecto quístico.

Impresión:
Nódulo sólido en mediastino anterior, que puede corresponder a recidiva tumoral o a adenopatía, que no ha variado de tamaño respecto a examen previo. Cambios cicatriciales pulmonares derechos. Nódulos pulmonares bilaterales de naturaleza indeterminada, sin cambios significativos de tamaño. Calcificaciones en arterias coronarias.